TC de tórax

Hallazgos:
Vía aérea principal permeable. Leve dilatación bronquial cilíndrica en língula y lóbulos inferiores. No se observa focos de condensación ni nódulos pulmonares de morfología sospechosa. Vidrio esmerilado bilateral difuso de distribución parcheada, de predominio peribroncovascular en los lóbulos superiores, se acompaña de algunas imágenes reticulares periféricas subpleurales, también mayores en los lóbulos superiores y aisladas bronquiolectasias por tracción. No se observa panal. Superficie pleural lisa, sin derrame. Ascenso del hemidiafragma derecho. Aumento de calibre del tronco de la arteria pulmonar, mide 31 mm. La aorta de calibre normal, con calcificaciones parietales. Corazón de tamaño normal, no se observa derrame pericárdico. Calcificaciones en arterias coronarias. Adenopatía paracardíaca derecha de 10 mm. Tornillo en cabeza humeral derecha. No se observa lesiones óseas de carácter agresivo. Secuela de fractura del segundo arco costal anterior derecho. Acentuados cambios degenerativos en columna vertebral. Hígado aumentado tamaño, de bordes nodulares y contornos romos. Linfonodos retroperitoneales levemente aumentados de tamaño.

Impresión:
Enfermedad pulmonar difusa con predominio de vidrio esmerilado. Entre los diagnósticos diferenciales considerar neumonitis por hipersensibilidad o enfermedad colágeno- vascular. Dilatación del tronco arterial pulmonar. Ateromatosis aortocoronaria.